INFORME DE TC DE TÓRAX
HALLAZGOS: Se logra adecuado contraste a nivel de la aorta y arteria pulmonar . No se observa imagen de disección o hematoma intramural. El calibre de la aorta es normal. Abundantes placas ateromatosas calcificadas en las paredes aorticas. Arteria pulmonar a nivel de la bifurcación de calibre normal. No se observan defectos de llene sugerentes de trombos. Discreto aumento de tamaño de las camaras cardiacas. No se observa derrame pericárdico. Signos de edema intersticial. Árbol tráqueo-bronquial principal permeable. Pulmones bien insuflados, sin imágenes de condensación ni nódulos. No se observa linfonodos mediastínicos aumentados de tamaño. Derrame pleural bilateral de moderada cuantia
IMPRESIÓN DIAGNÓSTICA: Sin evidencias de sindrome aórtico agudo. Edema pulmonar